DESCRIPCIÓN DE HALLAZGOS:
Se ha desarrollado una atelectasia completa lobar superior, que se proyecta hacia la región hiliar y de contornos bien definidos con el parénquima adyacente. No se observan imágenes sugerentes de obstrucción bronquial central. En el parénquima pulmonar aireado no se observan focos de condensación o nódulos sospechosos. Bandas parenquimatosas que corresponden atelectasias subsegmentarias o cicatriciales. Superficies pleurales normales. Arteria pulmonar de calibre normal. Aorta torácica trayecto y calibre conservado. Corazón de tamaño normal. No se observan adenopatías mediastínicas o evidentes adenopatías hiliares. El hilio derecho parcialmente evaluable por la atelectasia lobar superior. Linfonodos cervicales inferiores y axilares normales. Estructura ósea sin lesiones destructivas o infiltrativas. Glándulas suprarrenales normales. Nódulo en mama izquierda de 10 mm como hallazgo incidental

IMPRESIÓN:
Atelectasia completa del lóbulo superior derecho. Nódulo de mama izquierda.